TOMOGRAFÍA COMPUTADA DE TÓRAX
DESCRIPCIÓN DE HALLAZGOS: Se compara con tomografía computada previa del 15/11/2020. Los pulmones no se han reexpandido. Han disminuido las imágenes de condensación en los lóbulos inferiores. El compromiso de fibrosis residual no presenta cambios. La pleura visceral se observa engrosada en ambos pulmones. A izquierda ha disminuido el derrame pleural, persistiendo un componente laminar posterior. El extremo distal del drenaje pleural izquierdo se sitúa anterior en relación al neumotórax. A derecha persiste el derrame pleural basal posterior de leve a moderada cuantía. El extremo distal del drenaje pleural derecho se ubica en relación a este derrame. En hemitórax derecho se observa colección periférica extrapleural de 9 centímetros en el eje craneocaudal y 3 cm de espesor, con componente hiperdenso, posiblemente hemático, que ha disminuido discretamente con respecto a examen previo. Persiste un pequeño nivel hidroaéreo en su interior. Corazón sin cambios. Leve derrame pericárdico. Tubo endotraqueal en posición adecuada. Sonda transesofágica avanzada hasta estómago.